INFORME DE TC DE TÓRAX
DESCRIPCIÓN DE HALLAZGOS: Imagen pleural derecho en tercio medio insinuado en el plano de la cisura. Extenso derrame pleural derecho localizado fundamentalmente en el aspecto posterior y basal, identificándose abundantes imágenes hiper-densas espontáneas compatibles con coágulos. El lóbulo inferior derecho se observa completamente colapsado y condensado por atelectasia pasiva. También se observa atelectasia y condensación parcial del segmentos posterior del lóbulo superior derecho hasta donde alcanza el derrame pleural derecho antes mencionado. El tubo de drenaje pleural derecho prácticamente no guarda relación con este derrame. Pequeños lóculos intracisurales del derrame pleural. Derrame pleural laminar a izquierda. Pequeño foco de condensación en segmento basal posterior del lóbulo inferior izquierdo sin variaciones significativas. Persiste un discreto engrosamiento subpleural posiblemente por el hematoma residual en relación a las fracturas costales de los arcos costales anteriores a derecha. Persiste también una pequeña colección líquida de la región pectoral derecha.